DESCRIPCIÓN DE HALLAZGOS:
Tráquea y bronquios principales de calibre conservado y permeables. Grandes vasos de calibre y trayecto normales. Pulmones adecuadamente insuflados. No se observan signos de condensación. Leve disminución de tamaño del nódulo descrito en el segmento lateral del lóbulo medio, actualmente mide 3 mm. No se observa derrame pleural ni neumotórax. Corazón de tamaño normal. No se observa derrame pericárdico.

IMPRESIÓN:
Disminución de tamaño del nódulo pulmonar del lóbulo medio.